TC de tórax

Descripción de hallazgos:
Árbol traqueo bronquial principal permeable. Tubo traqueal a 4 cm de carina. Condensación completa del lóbulo inferior izquierdo. Atelectasia de los segmentos basales posterior y lateral del lóbulo inferior derecho. No se observa nódulos sospechosos. Nódulo calcificado de 5 mm en segmento anterior de lóbulo superior izquierdo, benigno (Imagen 114). Patrón en mosaico pulmonar bilateral, con imágenes en vidrio esmerilado de predominio tras y áreas periféricas de menor densidad. Engrosamiento septal liso leve, mayor en el lóbulo superior derecho. Derrame pleural laminar bilateral. Pericardio sin alteraciones. Corazón con aumento de tamaño de la aurícula izquierda. El tronco arterial pulmonar mide 31 mm. Catéter venoso central yugular derecho con extremo distal en vena cava superior. Ateromatosis cálcica subclavia derecha, aortica y coronaria. No se observa linfonodos mediastínicos aumentados de tamaño. Esqueleto torácico sin lesiones traumáticas ni infiltrativas evidentes. Sonda enteral avanzada a abdomen. Esplenomegalia.

Impresión:
Condensación del lóbulo inferior izquierdo. Atelectasia parcial del lóbulo inferior derecho. Derrame pleural laminar bilateral. Signos de edema pulmonar. Leve dilatación del tronco de la arteria pulmonar. Ateromatosis cálcica aortocoronaria.